Tomografía computada de tórax

Hallazgos:
Arbol tráqueo bronquial principal permeable. Pulmones regularmente insuflados. Los nódulos pulmonares en el lóbulo inferior izquierdo (imágenes 66, 99 y 100) permanecen estables. Atelectasia segmentaria para el segmento basal medial del lóbulo inferior derecho y banda atelectásica basal izquierda, sin cambios. Superficies pleurales sin alteraciones. Corazón de tamaño normal. Pericardio sin alteraciones. Grandes vasos mediastínicos de trayecto y calibre conservados. Cambios postquirúrgicos de esofagectomía con ascenso gástrico, sin cambios. No se identifican linfonodos mediastínicos aumentados de tamaño . Esqueleto torácico sin lesiones.

Impresión diagnóstica:
Cambios postquirúrgicos de esofagectomía con ascenso gástrico, sin signos de complicación. Nódulos pulmonares izquierdos de naturaleza indeterminado, sin cambios respecto del estudio previo.